Tomografía computada de tórax

Antecedentes clínicos:
Hipertensión arterial, Dislipidemia, tabaquismo.

Hallazgos:
El origen de las arterias coronarias es normal. Índice de calcio es de 444 UA (p mayor de 90). El tronco izquierdo en un vaso corto, de 5 mm. El trayecto valorable de las arterias coronarias es normal. La placa calcificada de mayor tamaño compromete el tronco coronario izquierdo. Corazón aumentado de tamaño, por dilatación del VI. No se observa derrame pericárdico. Tronco de la arteria pulmonar de calibre aumentado, mide 32 mm. Aorta torácica de calibre normal, con calcificaciones parietales. No se observan adenopatías ni derrame pleural. Linfonodo calcificado axilar izquierdo. Vía aérea principal permeable. No se observa focos de condensación ni nódulos pulmonares de carácter sospechoso. Disminución difusa de la densidad hepática. Calcificación en el lumen vesicular. Calcificaciones gruesas en la glándula suprarrenal izquierda. Sin lesiones óseas de carácter agresivo. Nódulo hipodenso cortical renal izquierdo, que puede corresponder a quiste.

Impresión:
Score de calcio de 444 UA (muy alto riesgo). Ateromatosis aortocoronaria. Dilatación ventricular izquierda y de la arteria pulmonar. Esteatosis hepática difusa. Colelitiasis.